TOMOGRAFÍA COMPUTADA DE TÓRAX
HALLAZGOS: En el parénquima persisten los numerosos nódulos con atenuación en vidrio esmerilado bilateral, de hasta 5 mm, sin cambios al comparar con estudios previos. No se observa aparición de nódulos sólidos. No se observa derrame pleural. Grandes vasos mediastínicos y corazón sin cambios. Leve cantidad de líquido pericárdico. Linfonodos hiliares y mediastínicos de tamaño normal. Vía venosa con extremo en tronco braquiocefálico, sin evidencias de trombosis. Nódulos tiroideos sin variaciones. No se identifican lesiones óseas.
IMPRESIÓN DIAGNÓSTICA: Nódulos pulmonares en vidrio esmerilado estables.